Informe de TC de tórax

Hallazgos:
Árbol tráqueo-bronquial principal permeable. Mínimas dilataciones bronquiolares en los lóbulos superiores. Grandes vasos mediastínicos de trayecto y calibre normal. Signos de segmentectomía en el lóbulo inferior izquierdo, con presencia de bandas parenquimatosas cicatriciales sin cambios significativos. Tres nódulos pulmonares sólidos de 3 mm en la língula superior (Imagen 103) y en los segmentos apicoposterior del LSI (imagen 87) y apical del LSD (imagen 81), que no presentan cambios con respecto al examen anterior. Persiste linfonodo con base en la cisura mayor pulmonar izquierda de similar tamaño. No se observa nódulos sospechosos. No se identifican adenopatías mediastínicas. No se observa derrame pleural ni pericárdico. Corazón de tamaño normal. Nódulo tiroideo hipodenso derecho, de 5 mm. Lesiones escleróticas en los cuerpos vertebrales de D3, L1 y L2, articulaciones glenohumerales y arcos costales sin cambios significativos.

Impresión:
Examen sin cambios significativos.